TC de tórax

Hallazgos descritos previamente en contexto de sindrome veno-lobar congenito, se presentan sin modificaciones. Árbol tráqueo-bronquial principal permeable. Vasos mediastínicos de calibre y trayecto normal. Tronco de arteria pulmonar de 23.2 mm, aorta ascendente de 35 mm y aorta descendente de 29 mm Calcificaciones en pared de arteria subclavia izquierda, arco aórtico y aorta descendente. Corazón en dextroposición, sin cambios La opacidad nodular superior izquierda se ha hecho más evidente y ha aumentado de tamaño; corresponde a un nódulo en vidrio esmerilado que mide 14.7mm, con componente sólido de 8 mm situado en segmento apicoposterior de lóbulo superior izquierdo. Granuloma calcificado en el segmento anterior del mismo lóbulo, sin cambios en relación a examen previo. Enfisema pulmonar sin cambios. No se observa derrame pleural. No se observa linfonodos mediastínicos aumentados de tamaño.

Impresión:
Nódulo pulmonar izquierdo en que ha aumentado de tamaño en relación a control anterior. Se sugiere estudio histológico. Síndrome veno-lobar congénito. Ateromatosis calcificada del arco aortico